Informe de TC de tórax
Hallazgos: AORTA TORACICA Válvula aortica : calcificación moderada (Grado 3) Válvula aórtica funcionalmente bicúspide, fusión de velos coronarios. Aorta ascendente : calcificación moderada , con algunas placas calcificadas. Mediciones de raíz aortica Anillo valvular aórtico Diámetro máx. de anillo 24.9 mm Diámetro min. de anillo 19.6 mm Área de anillo 4,02 cm 2 Perímetro: 7.4 cm Raíz aortica y aorta ascendente Senos de Valsalva: 29 x 29 x 28 mm Diámetro min unión sino-tubular: 23 x 23 mm Diámetro máximo aorta ascendente 31 x 30 mm Tronco coronario izq-anillo: 11.4 mm Coronaria derecha -anillo:13.5 mm ANGULO MEJOR PROYECCION DE TRABAJO Oblicua anterior izquierda : 37° ; Caudal: 12° ILIACAS DERECHO IZQUIERDO Diam min Calcio Tortuosidad Diam min Calcio Tortuosidad Ostium iliaca común 7 mm 1 no 8,7 mm no no Iliaca común 7mm no no 8,1 mm no no Iliaca externa 6 mm no no 5.5 mm no no Femoral común 6,3 mm 1 no 6,6 mm 1 no AORTA ABDOMINAL: Diam max 20 x 18 mm Diam min 15 x 15 mm AAA: no Grado de calcio : leve Estenosis arterias renales: no Otros hallazgos: Moderada calcificación de arterias coronarias. Metaplasia adiposa con adelgazamiento de la pared lateral del VI en el tercio medio y apical. Marcapaso en la región pectoral izquierda con electrodos continuos con extremos distales en aurícula y ventrículo derecho. Enfermedad pulmonar intersticial caracterizada por opacidad reticular fina intra lobulillar de distribución periférica sin panal.
Impresión diagnóstica: Ateromatosis cálcica aortocoronaria. Cicatriz de infarto de la pared lateral del VI. Enfermedad pulmonar intersticial fibrosa sin caracteres de especificidad.